Informe de TC de tórax
Descripción de hallazgos: La masa del lobulo inferior izquierdo persiste de similar tamaño con respecto a estudio previo. Persiste sin cambios significativos el derrame pleural loculado engrosamiento septal y el engrosamiento del intersticio axial en el pulmón izquierdo. Nodulos pulmonares y adenopatias mediastinicas sin cambios con respecto a examen previo. Grandes vasos mediastínicos de calibre conservado, permeables. Corazón de tamaño normal. Adenopatías axilares izquierdas sin variaciones
Impresión: Masa pulmonar de LII, nódulos pulmonares derechos y el compromiso del intersticio axial y periferico del pulmon izquierdo no presentan cambios significativos con respecto a estudio previo. Derrame pleural loculado a izquierda de similar cuantía con respecto a examen previo.